Tomografía computada de tórax
Hallazgos: Árbol tráqueo-bronquial principal permeable. No se observa imágenes de condensación ni nódulos de carácter sospechoso. Enfisema centrolobulillar y paraseptal bilateral, de predominio en los lóbulos superiores, moderado. Engrosamiento septal liso bilateral de predominio basal y periférico, asociado a bronquiolectasias por tracción, leve retículo e imágenes de vidrio esmerilado bibasales. No se observa panalizacion. Grandes vasos mediastínicos de trayecto y calibre normal. Calcificaciones parietales aórticas. Arteria pulmonar dentro del límite normal. No se observa derrame pleural. No se observa linfonodos mediastínicos aumentados de tamaño. Corazón de tamaño normal. Cambios degenerativos en columna dorsal, sin lesiones destructivas
Impresión diagnóstica: Enfisema pulmonar moderado y signos de enfermedad intersticial con fibrosis. Ateromatosis aórtica.